TC de tórax
Hallazgos: Tráquea y bronquios permeables, de calibre normal. Opacidades de aspecto atelectásico pulmonar basal bilateral. No se observan nódulos mayores de 3 mm. Superficies pleurales normales, sin derrame. Corazón aumentado de tamaño especialmente las cavidades derechas y la aurícula izquierda. Aorta torácica de trayecto y calibre normal. Importante aumento de calibre del tronco de la arteria pulmonar y sus ramas principales con un diámetro de 5,5 cm. No se observa derrame pericárdico. Linfonodos hiliares y mediastínicos de tamaño normal. Sonda enteral avanzada al abdomen.
Impresión: Bandas atelectásicas basales bilaterales. Signos de hipertensión pulmonar. Cardiomegalia.